Informe de TC de tórax
Hallazgos: Árbol tráqueo-bronquial principal permeable. Grandes vasos mediastínicos de trayecto y calibre normal. Pulmones bien insuflados, sin imágenes de condensación ni nódulos. No se observa derrame pleural. No se observa linfonodos mediastínicos aumentados de tamaño, el mayor de ellos de localización paratraqueal derecho de 10 mm de diámetro en su eje menor. Corazón de tamaño normal. Cambios degenerativos de la columna dorsal.
Impresión diagnóstica: Examen sin hallazgos patológicos. En particular se descarta la presencia de una masa mediastínica, por lo que el contorno descrito en radiografía correspondería a la pared de la aurícula izquierda.